Tomografía computada de tórax
Descripción de hallazgos: Traquea y bronquios principales permeables. Pulmones sin imágenes de condensación. Persisten sin variaciones los nódulos del segmento posterior del lóbulo superior derecho, conocidos (133); otros nódulos calcificados benignos en el mismo segmento. No han aparecido nuevos nódulos. No hay derrame pleural ni pericardico. Corazón de tamaño normal. Calcificaciones coronarias. Reemplazo adiposo septoapical en el VI. Grandes vasos mediastínicos de trayecto y calibre normales. Pequeñas calcificaciones parietales aórticas y en el origen de los troncos supraaórticos. No se observan linfonodos mediastínicos aumentados de tamaño. Esqueleto torácico sin lesiones de aspecto agresivo. Marcadores metálicos en mama derecha.
Impresión: Pequeños nódulos pulmonares en el lóbulo superior derecho, sin cambios. Ateromatosis aortocoronaria.